INFORME DE TC DE TÓRAX
HALLAZGOS: Tráquea y bronquios principales permeables. No han aparecido focos de condensación. Nódulo calcificado de 3 mm en segmento posterior del lóbulo superior derecho (imagen 108), sin cambios. No se identifica aparición de nódulos sospechosos. Grandes vasos mediastínicos de calibre normal. Tronco arterial pulmonar mide 22 mm. Corazón de tamaño conservado. Superficies pleurales y pericardio sin alteraciones. No se han agregado adenopatías mediastínicas ni hiliares. Reservorio de quimioterapia en región pectoral derecha con extremo distal en vena cava superior. No se identifican lesiones óseas de aspecto agresivo en el esqueleto torácico.
IMPRESIÓN: Examen sin evidencia de diseminación torácica de primario conocido. Pequeño nódulo calcificado en lóbulo superior derecho, de aspecto benigno, sin cambios.